Tomografía computada de tórax
Hallazgos: Árbol traqueo-bronquial principal permeable, de paredes levemente engrosadas. Tubo traqueal a 19 mm de la carina. Secreciones traqueales. Atelectasia de ambos lóbulos inferiores, casi completa a izquierda. Opacidades en vidrio esmerilado, de predominio en zonas de declive, posiblemente por hipoventilación. No se observa imágenes de condensación ni nódulos sospechosos. Leve derrame pleural bilateral, mayor a izquierda. Corazón de tamaño normal. Calcificaciones coronarias y aórticas. Leve derrame pericardico. Grandes vasos mediastínicos de trayecto y calibre normales. No se observa adenopatías. Esqueleto torácico sin lesiones traumáticas ni infiltrativas evidentes. Catéteres venosos centrales, el izquierdo con extremo en vena braquicefálica izquierda y el derecho insinuado en vena cava superior. Sonda enteral avanzada a abdomen. Marcado edema celular subcutáneo de la región cervical inferior y pectoral, mayor a izquierda, con leve enfisema de partes blandas. Liquido peritoneal periesplénico.
Impresión: Derrame pleural bilateral leve, mayor a izquierda, con atelectasia de lóbulos inferiores. Edema y mínimo enfisema de partes blandas cervical inferior y pectoral izquierdo. Leve derrame pericardico. Calcificaciones aortocoronarias. Ascitis.